TOMOGRAFÍA COMPUTADA DE TÓRAX
HALLAZGOS: Se logra adecuado contraste a nivel de arteria pulmonar y ramas segmentarias. No se observan defectos de llene sugerentes de trombos. Arteria pulmonar a nivel de la bifurcación de calibre normal, mide 25 mm. Cámaras cardiacas de tamaño normal, sin desviación de septo y con relación VD/VI menor a 1. Aorta torácica de calibre normal, permeable. Árbol tráqueo-bronquial principal permeable. En el mediastino anterior de observa una masa con densidad de partes blandas y pequeñas áreas hipodensas en su espesor. Mide 68 x 48 x 56 mm Pulmones bien insuflados, sin imágenes de condensación. Área parcheadas con densidad en vidrio esmerilado en ambas bases, asociado a algunas bandas atelectásicas. No se observa derrame pleural. Adenopatía en la ventana aorto pulmonar de 12 mm de diámetro menor, Incidentalmente se observa un quiste de aspecto simple de 23 mm, en la periferia del segmento II - IVA.
IMPRESIÓN: Examen sin evidencia de tromboembolismo pulmonar. Masa mediastínica anterior compatible con antecedente de timoma. Áreas parcheadas en vidrio esmerilado, inespecíficas. Adenopatía en la ventana aorto pulmonar Quiste hepático de aspecto simple.